Informe de TC de tórax
Hallazgos: Examen técnicamente adecuado, con buena opacificación de la arteria pulmonar y sus ramas. Se observan defectos de llene endovasculares en arteria para LID comprometiendo ramas tanto para segmento superior como basales. Se observa además compromiso de ramas para lóbulo medio y LSD. A izquierda se observa defecto de llene en arteria para LII comprometiendo todos sus segmentos y en arterias segmentarias para língula . Tronco de la arteria pulmonar de 21 mm de diámetro. Relación VD/VI menor a 1. Linfonodos mediastínicos de tamaño normal. Corazón de tamaño normal. Árbol traqueo-bronquial principal permeable. Atelectasias basales segmentarias bilaterales.
Impresión: Extenso tromboembolismo pulmonar lobar bilateral.